Tomografía computada de tórax
Descripción de hallazgos: Tráquea y bronquios principales permeables. No se observan focos de condensación pulmonar. El nódulo pulmonar del segmento apical del lóbulo superior derecho ha disminuiío de tamaño, mide actualmente 6 mm. El nódulo paraaórtico izquierdo también ha disminuído de tamaño y mide 6 mm. No han aparecido otros nódulos. Superficies pleurales normales. Grandes vasos de configuración y calibre conservado. Corazón de tamaño normal. No se observan linfonodos mediastínicos aumentados de tamaño.
Impresión diagnóstica: Disminución de tamaño de los nódulos pulmonares visualizados en estudio previo.